TC DE TÓRAX

DESCRIPCIÓN DE HALLAZGOS:
Traquea y bronquios fuentes permeables. Engrosamiento de las paredes bronquiales bilateral, especialmente en los lóbulos inferiores. No se observan focos de condensación. Tenues densidades centro-lobulillares y opacidades en vidrio esmerilado peribroncovasculares en los lóbulos inferiores. No se observa derrame pleural. Grandes vasos mediastínicos de calibre normal. Corazón de tamaño normal. Linfonodos mediastínicos de tamaño normal. Nódulo completamente calcificado de 11mm paralingular inferior, benigno. Pequeña hernia diafragmática posterior bilateral, con contenido adiposo. Calcificación de 1 mm en seno renal izquierdo, que pudiera corresponder a microlitiasis. Incurvación escoliótica de columna dorsal de convexidad derecha.

IMPRESIÓN:
Signos inflamatorios de la vía aérea distal y peribronquiales en los lóbulos inferiores, posiblemente de origen infeccioso.